TC de tórax

Hallazgos:
Tráquea y bronquios permeables, de calibre normal, sin imágenes patológicas endoluminales. Al comparar con estudio anterior han disminuido las opacidades en vidrio esmerilado y algunos de los focos de condensación que se observaban en estudio previo. Hay algunos que han aumentado de densidad, en particular foco de condensación ubicado en el segmento apical del lóbulo superior que a aumentado levemente. Discreto derrame pleural derecho. Corazón y grandes vasos sin cambios. Linfonodos hiliares y mediastínicos de tamaño normal.

Impresión:
Disminución de las opacidades pulmonares visibles en estudio anterior. Discreto derrame pleural derecho.